Informe de TC de tórax

Descripción de hallazgos:
Árbol traqueo bronquial principal permeable. Signos de lobectomía inferior izquierda sin evidencias de proliferación tumoral en torno al muñón quirúrgico. No se observan imágenes de condensación. Persisten algunas opacidades pulmonares, la mayoría de base pleural, de forma poligonal o lineal que no presentan variaciones con respecto al estudio anterior. A modo de ejemplo, opacidad basal izquierda en el segmento lingular inferior de 11 mm, sin variaciones significativas (imagen 135). Engrosamiento difuso de la pleura parietal anterior izquierda, de probable origen cicatricial, sin cambios. Corazón de tamaño normal. Grandes vasos mediastínicos de calibre y trayecto conservados. Tronco de la arteria pulmonar mide 23 mm. Dilatación de las arterias bronquiales. No se observan linfonodos mediastínicos aumentados de tamaño. Se observan destructivas en el esqueleto torácico.

Impresión:
Examen sin evidencia de recidiva o diseminación de primario conocido.